Informe de TC de tórax

Hallazgos:
Vía aérea principal permeable. No se observa focos de condensación. Bandas atelectásicas bibasales. Pequeños quistes pulmonares bilaterales, pequeños, no mayores de 5 mm, mayores en los lóbulos superiores. No se observa nódulos pulmonares sospechosos, tampoco derrame pleural. Grandes vasos mediastínicos permeables. Corazón de tamaño normal. No se observa derrame pericárdico. Adenopatías cervicales inferiores derechas, retropectorales y supraclaviculares derechas, paratraqueales superiores derechas e inferiores bilaterales, subcarinales, periesofágicas e hiliares derechas de hasta 23 mm en la región cervical inferior derecha, estas últimas determinan compresión de la vena yugular interna. Esqueleto torácico sin lesiones infiltrativas.

Impresión diagnóstica:
Adenopatías mediastínicas, cervicales inferiores, retropectorales, hiliares y supraclaviculares derechas. Pequeños quistes pulmonares bilaterales, inespecíficos.